TOMOGRAFÍA COMPUTADA DE TÓRAX

DESCRIPCIÓN DE HALLAZGOS:
Árbol tráqueo-bronquial principal permeable. Grandes vasos mediastínicos de trayecto y calibre normal. Persisten las bronquiectasias, impactación mucosa y engrosamiento bronquial al comparar con examenes previos principalmente en el LSD, asociadas opacidades nodulares en árbol en brote. Se ha agregado condensación y atelectasia parcial en el LSD con mayor compromiso de aspecto inflamatorio bronquial y peribronquial, y ha aumentado un foco de condensación en el lóbulo inferior izquierdo y las opacidades de árbol en brote adyacentes. No se observa derrame pleural. Dos nódulos de 5 mm y de 4 mm en LID sin cambios. Linfonodos mediastínicos no presentan aumento de tamaño en relación a examen previo. Corazón de tamaño normal, sin derrame pericardico.

IMPRESIÓN:
Control Ca de mama. Bronquiectasias bilaterales. Atelectasia parcial y condensación en el lóbulo superior derecho, y condensación de mayor cuantía en el LII, posiblemente de origen infeccioso. Se sugiere control. Nódulos en LID sin cambios respecto a examen previo.